TC DE TÓRAX

DESCRIPCIÓN DE HALLAZGOS:
Tráquea y bronquios principales permeables, de calibre normal. En el segmento anterior del lóbulo superior izquierdo, persiste un nódulo de aproximadamente 3 mm (imagen 48). Pequeños focos de condensación periféricos en ambos lóbulos inferiores, lóbulo medio y língula, no evidentes en estudio previo. No observo nódulos pulmonares sospechosos. No observo signos de linfangitis. En el mediastino no se demostró adenopatías. Corazón y vasos mediastínicos de calibre y trayecto normales.

IMPRESIÓN:
Nódulo pulmonar de lóbulo superior izquierdo estable. Los focos descritos en lóbulo medio - língula y lóbulos inferiores impresionan corresponder a neumonia organizada.